Tomografía computada de tórax
Descripción de hallazgos: Se logra adecuado contraste a nivel de arteria pulmonar y ramas segmentarias. No se observan defectos de llene sugerentes de trombos. Arteria pulmonar a nivel de la bifurcación de calibre normal, mide 26 mm de diámetro. Dilatación de arterias bronquiales con origen en aorta descendente, inespecífico. Cámaras cardiacas de tamaño normal, sin desviación de septo y con relación VD/VI menor a 1. Árbol tráqueo-bronquial principal permeable. Grandes vasos mediastínicos de trayecto y calibre normal. Algunas opacidades nodulares confluentes peribronquiales en el segmento superior de la língula y pequeñas opacidades en vidrio esmerilado en el segmento posterior del LSD. No se observa derrame pleural. No se observan linfonodos mediastínicos aumentados de tamaño.
Impresión: Examen negativo para tromboembolismo pulmonar. Opacidades nodulares parenquimatosas de predominio lingular, de probable origen inflamatorio-infeccioso. Dilatación de arterias bronquiales, inespecífico.